Informe de TC de tórax
Antecedentes clínicos: Sarcoma dorsal de bajo grado operado.
Hallazgos: Vía aérea permeable. No se observan focos de condensación ni nódulos sospechosos. Pleura normal. Aorta de calibre conservado. Arteria pulmonar en el límite de la normalidad. Drenaje venoso anómalo parcial del lóbulo superior derecho. Aumento de tamaño de cavidades cardíacas derechas. Linfonodos hiliares y mediastínicos de tamaño normal. Estructura ósea sin lesiones destructivas o infiltrativas. Cambios quirúrgicos de la región dorsal con resección de piel más amplia que en estudio previo. No se observan procesos expansivos en las partes blandas de la pared torácica. Fractura del aspecto anterior de la quinta costilla derecha.
Impresión diagnóstica: Sin evidencia de diseminación torácica. Cambios quirúrgicos dorsales. Fractura costal derecha.